TOMOGRAFÍA COMPUTADA DE TÓRAX

ANTECEDENTES:
CA gástrico. Etapificación.

DESCRIPCIÓN DE HALLAZGOS:
Tráquea y bronquios permeables. No se observan nódulos sospechosos. Signos de enfermedad pulmonar intersticial caracterizado por retículo periférico, subpleural asociado a escasas bronquiectasia por tracción y discreto vidrio esmerilado en las zonas de reticulado. No se observan focos de condensación, micronódulos o panalización. Superficies pleurales normales. Aorta torácica y arteria pulmonar de calibre conservado. Corazón de tamaño normal. No se observan adenopatías hiliares o mediastínicas. Sonda enteral avanzada al abdomen. Linfonodos supraclaviculares y axilares normales. Tiroides con nódulos en su espesor. No se observan lesiones óseas.

IMPRESIÓN:
Examen sin hallazgos sugerentes de diseminación secundaria en el tórax. Signos de enfermedad pulmonar intersticial con patrón de posible UIP. Bocio nodular.